Hallazgos:
Árbol traqueo-bronquial principal permeable. No se observa focos de condensación. Nódulo calcificado a 3 mm del segmento basal anterior del lóbulo inferior derecho, benigno. No se identifica nódulos mayores de 5 mm. Imágenes aisladas de enfisema centrolobulillar. No se visualiza engrosamiento ni derrame pleural. Tampoco hay neumotórax. Corazón de tamaño normal. No se observa engrosamiento ni derrame pericárdico. El tronco de la arteria pulmonar mide 31mm. El resto de los grandes vasos mediastínicos son de calibre conservados. No se observa adenopatías hiliares ni mediastínicas. Catéter de reservorio pectoral derecho con extremo distal en vena cava superior. Esqueleto torácico sin evidencia lesión ósea traumática ni destructiva.

Impresión:
Examen sin evidencia de metástasis de primario conocido. Leve dilatación del tronco de la arteria pulmonar.